Informe de TC de tórax

Descripción de hallazgos:
Traquea y bronquios permeables, de calibre conservado. Signos de enfermedad pulmonar intersticial, caracterizado por opacidades lineales de predominio periférico y peribroncovascular, interfases irregulares y aumento de densidad en vidrio esmerilado en estas mismas zonas. Escasas imágenes de dilatación bronquial. No se observa panalización. No hay focos de condensación o nódulos sospechosos. Superficies pleural normales. Grandes vasos de trayecto y calibre conservado- Corazón de tamaño normal. leve cantidad de líquido pericárdico. Linfonodos hiliares mediastínicos de tamaño normal. Pequeña hernia hiatal por deslizamiento. Glándula tiroides levemente aumentada de tamaño con un nódulo mal definido a derecha. Dos nódulos mamario derechos de 13 mm. Aerobilia.

Impresión diagnóstica:
Signos de enfermedad intersticial con algunos elementos de fibrosis, con patrón de posible UIP. Mínimo derrame pericárdico Hernia hiatal. Bocio.